Tomografía computada de tórax
Hallazgos: Vía aérea principal permeable. No se observan focos de condensación ni nódulos sospechosos. Finas bandas atelectásicas bibasales. Superficies pleurales sin alteraciones. Corazón de tamaño normal. Calcificaciones coronarias. Calcificaciones en plano valvular aórtico y tricuspídeo. Pericardio fino. Grandes vasos mediastínicos de trayecto calibre normal. Placas de ateromas calcificadas parietales aórticas y en troncos supraaórticos. No se observan adenopatías mediastínicas. Esófago de calibre normal, sin colecciones ni cambios inflamatorios adyacentes, tampoco evidente filtración del medio de contraste endoluminal. Persiste engrosamiento parietal concéntrico de aspecto inflamatorio del esófago proximal y medio, se ha retirado el cuerpo extraño del tercio medio visible previamente. Sonda enteral con extremo distal en antro gástrico. Contenido denso en el lumen vesicular por uso contraste previo. Pequeña imagen densa adyacente a la pared del fondo gástrico sin cambios. Quiste renal izquierdo sin cambios. No se observa lesiones óseas de aspecto agresivo.
Impresión: Signos de esofagitis sin evidencia de perforación por este método. Ateromatosis aortocoronaria y supraaórtica. Degeneración esclerótica valvular aórtica y tricuspídea.